Informe de TC de tórax

Hallazgos:
Vía aérea principal permeable. Tubo endotraqueal con extremo a 2.1 cm. de la carina. Opacidades en vidrio esmerilado pulmonares bilaterales de predominio en lóbulos superiores, posiblemente por hipoventilación. Pequeños focos de condensación perifericos en ambos lóbulos inferiores. Leve derrame pleural bilateral. Grandes vasos mediastínicos de trayecto conservado. Aumento de calibre de la aorta ascendente, mide 42 mm. No se observa imágenes sugerentes de sangrado activo intratorácico. Corazón levemente aumentado de tamaño, con crecimiento bi auricular. Prótesis valvular aórtica. Moderado derrame pericárdico . Sonda enteral con extremo avanzado de abdomen. Suturas metálicas de esternotomía continuas.

Impresión:
Focos de condensación bibasales. Leve derrame pleural bilateral. Dilatación de la aorta ascendente. Leve cardiomegalia con crecimiento biauricular. Moderado derrame pericárdico. Opacidades en vidrio esmerilado bilaterales, inespecíficas, posiblemente por hipoinsuflación pulmonar.